TC de tórax
Hallazgos: Árbol tráqueo-bronquial principal permeable. Grandes vasos mediastínicos de trayecto y calibre normal. Tronco de arteria pulmonar mide 27 mm, se observa defecto de llene en rama de segmento basal anteromedial de LII y superior del LID, de la arteria pulmonar, sugerente de trombo. Ateromatosis calcica de la aorta. Corazón de tamaño limite alto, con aumento de tamaño de aurícula izquierda. Pulmones bien insuflados, leves signos de enfisema centrolobulillar, atelectasias lineales en lingula, lóbulo medio y segmentos basales bilaterales. Condensacion periferica del segmento apical del LID, sugerente de infarto. Multiples nódulos pulmonares menores de 3mm en ambos campos, nodulos calcificados en LII. Se observa derrame pleural bilateral, mayor a derecha, con atelectasia pasiva. Linfonodos subcarinales e hiliares izquierdas calcificadas. Adenopatia de 17 mm retroesofagica a nivel de la ventana AP.
Impresión: Signos de tromboembolismo pulmonar bilateral. Derrame pleural bilateral, mayor a derecha, con atelectasia pasiva. Múltiples pequeños nódulos pulmonares. Adenopatía mediastínica. Leve enfisema centrolobulillar.